Hallazgos: Árbol tráqueo-bronquial principal permeable. Aorta de calibre y trayecto normal, sin evidencia de lesiones traumáticas. Arteria pulmonar de calibre normal. Corazón de tamaño normal. Pericardio sin alteraciones. Pulmones bien insuflados, no se identifican focos de condensación. Nódulo pulmonar de 4 mm con base pleural en el segmento apico-posterior del LSI. No se observa derrame pleural ni neumotórax. No se observa linfonodos mediastínicos aumentados de tamaño. En el tercio proximal del esternón se identifica pequeño resalte cortical anterior. No se identifican fracturas costales ni vertebrales.
Impresión: Resalte cortical anterior en el tercio proximal del esternón, compatible con fractura no desplazada. Pequeño nódulo pulmonar izquierdo, de aspecto indeterminado.